Informe de TC de tórax
Hallazgos: Árbol traqueo-bronquial principal permeable. Dos divertículos traqueales, el mayor a izquierda, mide 14 mm, sin cambios respecto a estudio previo. Cambios de aspecto secuelar en el lóbulo superior derecho, caracterizados por disminución de volumen de éste, condensación, bronquiectasias por tracción, bronquiolectasias y presencia de bronquiolitos, impresionan de similar cuantía, El lóbulo medio sin cambios significativos. En el lóbulo inferior derecho, impresiona haber aumento del componente fibrotico, con mayor representación de las imágenes de panalización, destacando también, imágenes parchadas de condensación de distribución peribroncovascular, presentes en estudio previo. Leve componente difuso de vidrio esmerilado en este lóbulo. En el lóbulo superior izquierdo, persiten algunas imágenes parchadas de condensación, con aumento de tamaño del enfisema paraseptal de la língula. Leve aumento del componente fibrotico en el lóbulo inferior izquierdo, reflejado en mayor representación de áreas de las panalización. Las superficies pleurales no demuestran cambios significativos. Leve derrame pericárdico leve. Corazón de tamaño normal. Dilatación del tronco de la arteria pulmonar, mide 34 mm. Aorta elongada, con calcificaciones a nivel del cayado aórtico. Adenopatías paratraqueales derechas, subcarinales, en ventana aorto pulmonar y peraesofágicas, sin cambios significativos Reservorio de quimioterapia subpectoral derecho, con su extremo distal a nivel de vena cava superior. Esqueleto torácico sin lesiones traumáticas ni infiltrativas evidentes.
Impresión: Enfermedad pulmonar difusa, con leve progresión del componente fibrótico respecto a estudio previo Dilatación del tronco de la arteria pulmonar. Adenopatías mediastínicas, inespecíficas, ya presentes en estudios previos, sin cambios.. Leve derrame pericárdico.